Descripción de hallazgos: Tráquea y bronquios de calibre normal, permeables. No se han agregado lesiones nodulares pulmonares ni áreas de condensación. No hay evidencia de derrame. Corazón de tamaño y configuración normales. Arteria pulmonar de calibre normal. Aorta de calibre y trayecto normales. Tronco vasculares supraaórticos sin alteraciones. No se han agregado adenopatías en mediastino. Esófago sin lesiones. No se observan lesiones óseas destructivas.
Impresión: Examen sin evidencias de diseminación al tórax.